Hallazgos:
Artefacto de movimiento mayor en las bases pulmonares lo que degrada la calidad de la imagen. Árbol traqueo-bronquial principal permeable. Pequeñas áreas de vidrio esmerilado parcheado en el segmento anterior del lóbulo superior izquierdo de carácter inespecífico. Derrame pleural bilateral, moderado a derecha y leve a izquierda, asociado a atelectasia y condensación en base derecha. Cardiomegalia. Marcapaso ubicado en tejido celular subcutáneo del hemitórax superior izquierdo con cables continuos . Electrodos en aurícula derecha, ventrículo derecho y en pared del ventrículo izquierdo a traves de rama tributaria del seno coronario. Tronco de la arteria pulmonar levemente aumentada de diámetro, mide 35 mm sin imágenes endoluminales sugerentes de trombos en sus ramas centrales. Aorta ascendente mide 35 mm y la descendente 28 mm de diámetro respectivamente con algunas placas ateromatosas calcificadas en su pared. Vasos colaterales en hemitórax superior izquierdo. Alambres en esternotomía continuos. Sonda nasoenteral con extremo distal en estómago.

Impresión:
Derrame pleural bilateral mayor a derecha, asociado a condensación y atelectasia basal derecha. Pequeñas áreas de vidrio esmerilado pulmonar de carácter inespecífico, considerar origen infeccioso.